Hallazgos: Árbol tráqueo-bronquial principal permeable. Grandes vasos mediastínicos de trayecto y calibre normal. Placa de ateroma en arco aórtico. Se observan áreas de opacidad en vidrio esmerilado en regiones subpleurales de los lóbulos inferiores que persisten en prono. No se observan bronquiectasias ni imágenes en panal. Imágenes aisladas de enfisema centrolobulillar. No se observan nódulos sospechosos mayores de 4mm. No se observa derrame pleural. No se observa linfonodos mediastínicos aumentados de tamaño en rango patológico. Corazón de tamaño normal.
Impresión: Opacidad en vidrio esmerilado inespecíficos. En contexto de paciente fumador cabe plantear posibilidad de Neumonia Descamativa. Considerar como diagnóstico diferencial Neumonia intersticial no específica. Enfisema pulmonar leve. Ateromatosis aórtica.